DESCRIPCIÓN DE HALLAZGOS:
Árbol tráqueo-bronquial principal permeable. Grandes vasos mediastínicos de trayecto y calibre normal. Colección en mediastino anterior, no loculada, de 12 cm de extensión craneocaudal y 2 cm de espesor que produce un aumento de la atenuación de la grasa que rodea la colección y contiene burbujas de aire. Tiene antecedente de drenaje previo. En relación al estudio anterior se observa disminución de tamaño de la colección. Pulmones bien insuflados, sin imágenes de condensación ni nódulos. No se observa derrame pleural. No se observan linfonodos mediastínicos aumentados de tamaño. Corazón de tamaño normal. Nódulo tiroídeo izquierdo hipodenso. Enfisema paraseptal leve. Suturas de esternotomía indemnes. Los bordes de la esternotomía presentan signos de osteolitis y se observa burbujas de gas en la esponjosa del extremo distal del esternón, hallazgos que sugieren osteomielitis. Opacidades reticulares pulmonares bilaterales y bronquiectasias por tracción de predominio basal y periférico. Algunos focos de panalización en lóbulo medio y LID. Placas de calcio en aorta y coronarias. Imagen quística renal derecha.

IMPRESIÓN DIAGNÓSTICA:
Disminución de tamaño de la colección mediastínica anterior. Signos sugerentes de osteomielitis en relación a esternotomía. Enfermedad pulmonar intersticial con elementos de fibrosis. Leve enfisema pulmonar.